Informe de TC de tórax

Hallazgos:
Árbol tráqueo-bronquial principal permeable. No se observa imágenes de condensación ni nódulos sospechosos. Atelectasias subsegmentarias en los lóbulos medio, língula y lóbulos inferiores. Superficie pleural y pericardio sin alteraciones. Corazón aumentado de tamaño, con crecimiento de la aurícula izquierda. Grandes vasos mediastínicos de trayecto y calibre normales. Calcificaciones parietales aórticas y de los vasos supraaórticos. No se observa linfonodos mediastínicos aumentados de tamaño. Hernia hiatal por deslizamiento, con ascenso del fondo gástrico. Esqueleto torácico sin lesiones traumáticas ni infiltrativas evidentes.

Impresión diagnóstica:
Atelectasias subsegmentarias bilaterales. Cardiomegalia. Ateromatosis aórtica y de vasos supraaórticos. Hernia hiatal.